TC de tórax
Antecedentes clínicos: Espondilodiscitis T5-T6. Colección paravertebral derecha.
Descripción de hallazgos: Destrucción de las plataformas vertebrales de T5 y T6 , con discreta extensión de lesiones líticas hacia el cuerpo vertebral T5, sin cambios significativos en el acuñamiento de estos cuerpos vertebrales. El proceso inflamatorio adyacente con formación de una colección a derecha no presenta cambios significativos. Las imágenes de trombo en ramas segmentarias de ambos lóbulos inferiores han desaparecido. Tronco de la arteria pulmonar de calibre normal. Ateromatosis aórtica y de vasos supraaórticos parcialmente calcificada. Bandas atelectásicas bibasales y derrame pleural laminar bilateral. Tronco de la arteria pulmonar de calibre normal. Corazón de tamaño normal. Ateromatosis coronaria y calcificación en válvula aórtica. Pericardio sin alteraciones. Tráquea y bronquios principales permeables, con secreciones adheridas a su pared. No se observa linfonodos mediastínicos aumentada tamaño. Enfisema paraseptal de leve bilateral de predominio apical.